Tomografía computada de tórax

Hallazgos:
Árbol traqueo-bronquial principal permeable. No se observan imágenes de condensación ni nódulos sospechosos. Superficies pleurales y pericardio sin alteraciones. Corazón de tamaño normal. Ateromatosis coronaria calcificada. Dilatación del tronco de la arteria pulmonar, mide 32 mm. El resto de los grandes vasos mediastínicos mantienen trayecto y calibre normales. No se observan linfonodos mediastínicos aumentados de tamaño. Hernia hiatal por deslizamiento. Esófago levemente dilatado en su tercio distal. Esqueleto torácico sin lesiones.

Impresión:
Ateromatosis coronaria calcificada. Dilatación del tronco de la arteria pulmonar.